ANTECEDENTES:
Control.

DESCRIPCIÓN DE HALLAZGOS:
Tráquea y bronquios permeables. No se observan focos de condensación o nódulos mayores de 3 mm. Superficies pleurales normales. Aorta torácica y arteria pulmonar de calibre conservado. Corazón de tamaño normal. Linfonodos hiliares y mediastínicos normales. Estructura ósea sin lesiones destructivas o infiltrativas. Esteatosis hepática. El riñón izquierdo parcialmente visible, impresiona atrófico.

IMPRESIÓN DIAGNÓSTICA:
Examen de tórax sin hallazgos significativos.